Informe de TC de tórax

Hallazgos:
Aorta torácica trayecto y calibre conservado. Arteria pulmonar de calibre normal. No se observan signos evidentes de tromboembolismo pulmonar. Arterias bronquiales de calibre conservado. Examen tomado en espiración. Parénquima pulmonar sin focos de condensación ni signos de sangramiento. Enfisema pulmonar centrolobulillar y paraseptal mayor en las regiones superiores. Derrame pleural bilateral leve mayor a derecha con atelectasia pasiva del pulmón adyacente.